TC DE TÓRAX

DESCRIPCIÓN DE HALLAZGOS:
Examen técnicamente adecuado, con buena opacificación de la arteria pulmonar y sus ramas. No se observan defectos de llene en el árbol arterial pulmonar compatibles con trombos. Tronco de la arteria pulmonar de 29 mm de diámetro. La dilatación del VD, con relación VD/VI < 1. Calcificaciones de las arterias coronarias. Grandes vasos mediastínicos de trayecto y calibre normales. Placas de ateroma mixtas en troncos supraaórticos, arco aórtico y aorta descendente. Placa mixta en arteria subclavia izquierda, con disminución del lumen vascular cercano a 40%. Adenopatías paratraqueal inferior izquierda y derecha de 11 mm y 10 mm respectivamente. Linfonodo hiliar derecho de 9 mm. Pericardio sin alteraciones. Árbol traqueo-bronquial principal permeable. Engrosamiento bronquial y pequeñas impactaciones mucosas en algunos bronquiolos subsegmentarios para los lóbulos inferiores. Enfisema centroacinar parcialmente confluente de predominio en lóbulos superiores. Leve enfisema paraseptal. Moderado derrame pleural derecho y leve a izquierda, con atelectasias segmentarias de ambos lóbulos inferiores, de predominio a derecha. Asocia leve engrosamiento de los septos en ambas bases. Bandas atelectásicas en lóbulo medio. No se observan focos de condensación ni nódulos de carácter sospechoso. No se observa lesiones óseas traumáticas ni infiltrativas evidentes en el esqueleto torácico. Cambios degenerativos multisegmentarios de la columna dorsolumbar.

IMPRESIÓN:
Estudio sin evidencia tromboembolismo pulmonar. Moderado derrame pleural derecho y leve izquierdo, con atelectasias subsegmentarias de ambos lóbulos inferiores, mayor a derecha Adenopatías paratraqueales inespecíficas. Moderado enfisema pulmonar. Ateromatosis aortocoronaria y de troncos supraaórticos.